Descripción de hallazgos: Atelectasias bibasales subsegmentarias. No se observan focos de condensación ni nódulos pulmonares. No se identifica derrame pleural ni pericárdico. Vasos mediastínicos permeables y de calibre conservado. Ateromatosis aórtica. Reservorio de quimioterapia pectoral derecho, con catéter con extremo distal no es visualizado de forma clara por la cantidad de medio de contraste en vena subclavia y cava superior. No se observan linfonodos mediastínicos, hiliares ni axilares aumentados de tamaño. Ya no se visualiza el nódulo mamario izquierdo visto en el examen previo. No se observan lesiones óseas traumáticas ni destructivas.
Impresión diagnóstica: Examen sin evidencia de diseminación torácica. Ateromatosis aórtica.